INFORME DE TC DE TÓRAX

DESCRIPCIÓN DE HALLAZGOS:
Examen técnicamente adecuado, con buena opacificación de la arteria pulmonar y sus ramas. No se observa defectos de llene en el árbol arterial pulmonar compatibles con trombos. Tronco de la arteria pulmonar de 28 mm de diámetro. Aorta torácica de calibre normal. Válvula protésica aórtica. Cámaras cardiacas de tamaño conservado, con relación VD/VI < 1. Calcificaciones en arterias coronarias. Signos de cirugía de revascularización miocárdica. Leve cantidad de líquido pericárdico. Tráquea y bronquios principales permeables. Engrosamiento bronquial difuso. No se observa linfonodos mediastínicos aumentados de tamaño. Leve cantidad de líquido y aumento de densidad en el tejido adiposo mediastínico anterior, de aspecto postquirúrgico. No se delimita colecciones. No se observa imágenes de condensación. Ha aparecido una opacidad nodular sólida 15 mm en el segmento anterior del lóbulo superior derecho, inespecífica. Engrosamiento septal liso pulmonar bilateral asociado a tenue vidrio esmerilado perihiliar y algunos focos parcheadas de relleno alveolar. Derrame pleural bilateral laminar. Atelectasias subsegmentarias bilaterales basales y en el lóbulo superior izquierdo. Esqueleto torácico sin lesiones traumáticas ni infiltrativas evidentes. Suturas metálicas esternotomía en línea media, continuos. Electrodos epicárdicos.

IMPRESIÓN DIAGNÓSTICA:
Examen sin evidencias de tromboembolismo pulmonar. Signos de edema pulmonar. Derrame pleural bilateral laminar. Ateromatosis aortocoronaria.